TC de tórax
Descripción de hallazgos: Situs solitus atrial, bronquial y abdominal. Árbol tráqueo-bronquial principal permeable. No se identifican imágenes de condensación. Se identifica nódulo mixto pequeño, de 4 mm en el segmento superior del lóbulo inferior izquierdo. No se identifican otros nódulos mayores a 4 mm en el presente estudio. En el LII se identifican bronquiectasias cilíndricas en todos los segmentos, En la língula se identifican bronquiectasias varicosas, que impresionan de paredes engrosadas, asociadas a disminución de volumen del segmento pulmonar. Atrapamiento aéreo basal izquierdo. Pleura y pericardio sin alteraciones. Como variante se identifica cayado aórtico doble, dominante a derecha e hipoplásico en el lado izquierdo, con nacimiento en espejo de troncos supra-aórticos. Se observa elongación y dilatación de aspecto diverticular medial a nivel de la porción proximal de la aorta descendente de aproximadamente 11 mm, desde donde se observa una pequeña arteria hipoplásica, comunicada con la subclavia izquierda formando un anillo vascular. La aorta descendente tiene un trayecto por el lado derecho del esófago. No se observan linfonodos mayores a 10 mm. Corazón de tamaño normal, sin alteraciones estructurales visibles. No se observan lesiones óseas destructivas. Nódulo tiroideo izquierdo, se puede caracterizar de mejor manera con estudio ecográfico.
Impresión: Bronquiectasias en el lóbulo inferior izquierdo y língula asociadas a la presencia de atrapamiento aéreo reflejando enfermedad de la vía aérea distal (bronquiolitis constrictiva) Doble arco aórtico con arco derecho dominante e hipoplasia del arco izquierdo.